INFORME DE TC DE TÓRAX
HALLAZGOS: Examen técnicamente adecuado, con buena opacificación de la arteria pulmonar y sus ramas. No se observan defectos de llene en el árbol arterial pulmonar compatibles con trombos. Tronco de la arteria pulmonar de 27 mm de diámetro. Cámaras cardiacas de tamaño conservado, con relación VD/VI < 1. Calcificaciones a nivel del plano valvular aórtico. No se observa derrame pericárdico. Árbol traqueo-bronquial principal permeable. Innumerables nódulos y masas pulmonares bilaterales, algunos de ellos confluentes, de mayor cuantía y tamaño que en examen previo. Ateromatosis cálcica aórtica. Adenopatías cervicales inferiores, mediastínicas e hiliares bilaterales, algunas con centro necrótico, las mayores a nivel subcarinal de hasta 18 mm. En el hilio izquierdo presentan calcificaciones puntiformes. Leve derrame pleural derecho. Esqueleto torácico sin alteraciones significativas.
IMPRESIÓN: Examen sin evidencias de tromboembolismo pulmonar ni síndrome aortico agudo. Nódulos pulmonares bilaterales compatibles con implantes neoplásicos secundarios, de mayor cuantía y tamaño que en examen previo. Adenopatías cervicales inferiores, mediastínicas e hiliares bilaterales, algunas de centro necrótico Ateromatosis cálcica aórtica.